Informe de TC de tórax
Hallazgos: Aorta torácica de calibre normal en todos sus segmentos, sin calcificación parietal significativa en segmento ascendente. Leve de ateromatosis cálcica en el arco y aorta descendente. Mínima calcificación en el plano valvular aórtico Origen convencional de los troncos supraaórticos. Pericardio fino, sin derrame. No se observan adherencias del pericardio a la pared anterior del tórax. Corazón de tamaño normal. Extensas calcificaciones de vasos coronarios. Vía aérea principal permeable. No se identifica focos de condensación, nódulos sospechosos ni derrame pleural. Trazas de enfisema pulmonar centroacinar. Grandes vasos mediastínicos de calibre y trayecto conservados. No se identifica adenopatías mediastínicas. Esqueleto torácico sin lesiones infiltrativas. Esteatosis hepática. Colecistolitiasis.
Impresión: Leve calcificación aórtica, no identificando calcificaciones en el segmento ascendente. Enfermedad ateromatosa de vasos coronarios. Trazas de enfisema pulmonar. Esteatosis hepática. Colecistolitiasis.